Informe de TC de tórax
Hallazgos: Se observa enfermedad pulmonar difusa con patrón predominante de vidrio esmerilado, con lobulillos intercalados de mayor transparencia. Se observa elementos de fibrosis de distribución peribroncovascular, caracterizada por retículo-intralobulillar y bronquiolectasias. No se observa panal. El árbol traqueobronquial principal se observa permeable. Linfonodos discretamente aumentados de tamaño hasta 11 mm. paraesofágicos superiores a derecha y algunos pretraqueales. Tronco de la arteria pulmonar de calibre normal. Calcificaciones parietales aórticas. No presenta variaciones significativas con respecto a tomografía computada previa del 21/06/2011. Cámaras cardiacas discretamente aumentadas de tamaño. Extensas calcificaciones en el anillo de la válvula mitral. Calcificaciones en arterias coronarias.
Impresión: Enfermedad pulmonar difusa con elementos de fibrosis. El patrón de las imágenes es compatible con una neumonitis por hipersensibilidad.